Tomografía computada de tórax

Descripción de hallazgos:
Árbol traqueo-bronquial principal permeable. Pulmones adecuadamente insuflados, sin imágenes de condensación ni nódulos sospechosos. Pequeño granuloma calcificado derecho. Trazas de enfisema pulmonar centroacinar. Algunas bandas atelectásicas bibasales. Superficies pleurales y pericardio sin alteraciones. Corazón de tamaño normal. Grandes vasos mediastínicos de trayecto y calibre normales. Calcificaciones parietales aórticas y en arteria subclavia izquierda. No se observan linfonodos mediastínicos aumentados de tamaño. Esqueleto torácico sin lesiones traumáticas ni destructivas evidentes. Incidentalmente en segmentos visibles del abdomen se aprecian lesiones hepáticas hipodensas, la de mayor tamaño de 8 mm en segmento II y cálculos en la vesícula biliar.

Impresión diagnóstica:
Trazas de enfisema pulmonar. Leve ateromatosis aórtica y de vasos supraaórticos. Lesiones hepáticas hipodensas, no caracterizables en este estudio no contrastado. Colecistolitiasis.